Descripción de hallazgos:
Árbol traqueo-bronquial principal permeable. Contenido hipodenso en bronquio fuente derecho que se moviliza con la tos, correspondiendo a secreciones. Múltiples áreas de relleno alveolar bilaterales de predominio peribroncovascular, algunas rodeadas por halo de vidrio esmerilado. No se observan cavitaciones. Atelectasias subsegmentarias bibasales. Superficies pleurales sin alteraciones. Leve derrame pericárdico. Corazón de tamaño normal. Linfonodos mediastínicos paratraqueales superiores derechos, subaórticos e hilares bilaterales aumentados de tamaño, hasta 11 mm. Grandes vasos mediastínicos de trayecto y calibre normales. Esqueleto torácico sin lesiones traumáticas ni infiltrativas evidentes.

Impresión diagnóstica:
Múltiples imágenes de relleno alveolar bilaterales con halo de vidrio esmerilado periférico. Considerar origen inflamatorio-infeccioso. Dado el contexto clínico, considerar en los diagnósticos diferenciales aspergilosis angio-invasiva. Adenopatías mediastínicas e hiliares. Leve derrame pericárdico.